TC de tórax
Hallazgos: Vía aérea principal permeable. Engrosamiento de las paredes bronquiales bilateral, especialmente en el lóbulo inferior derecho. Menor volumen pulmonar derecho. Bandas parenquimatosas densas asociadas a bronquiolectasias y bronquioectasias por tracción en el pulmón derecho que determinan atelectasia parcial del lóbulo inferior derecho y lóbulo medio, de aspecto residual, sin variaciones. Enfisema centrolobulillar leve. Condensación y atelectasia de gran parte del lóbulo inferior izquierdo. Derrame pleural izquierdo moderado con algunas imágenes lineales densas en su interior, contornos convexos y leve realce de la pleura parietal. Derrame pleural laminar derecho. No se observa neumotórax. Aorta ascendente mide hasta 40 mm, con extensas placas de ateroma parietales calcificadas aórticas y en troncos supraaórticos. Tronco de la arteria pulmonar de calibre conservado. Corazón aumentado de tamaño. Calcificación de las arterias coronarias y de los planos valvulares aórtico y mitral. Leve aumento de grosor de las paredes del ventrículo izquierdo. No se observan linfonodos mediastínicos mayores de 10 mm.
Impresión diagnóstica: Derrame pleural izquierdo moderado con signos de complicación. Condensación y atelectasia del lóbulo inferior izquierdo. Derrame pleural laminar derecho. Cambios de aspecto residual en el pulmón derecho. Ateromatosis aórtica, de troncos supraaórticos y de arterias coronarias y dilatación de aorta ascendente. Cardiomegalia e hipertrofia ventricular izquierda.